Tomografía computada de tórax

Descripción de hallazgos:
Árbol traqueo-bronquial permeable. Persiste nódulo de 5 mm en el lóbulo medio y el pequeño nódulo de 2 mm en el segmento apical del lóbulo inferior izquierdo sin variaciones de morfología ni tamaño. Nódulo periférico de 3 mm en el segmento basal posterior derecho, sin cambios. Opacidades de aspecto cicatricial apicales y en el lóbulo inferior derecho, sin variaciones. Calcificación pleural izquierda, mide 17 mm en eje mayor antero posterior, sin cambios. Grandes vasos de configuración y calibre conservado. Ateromatosis aórtica. Corazón de tamaño normal. No se observan linfonodos hiliares o mediastínicos aumentados de tamaño.

Impresión:
Nódulos pulmonares bilaterales sin cambios al comparar con estudio previo.